TC de tórax
Descripción de hallazgos: Examen técnicamente adecuado, con buena opacificación de la arteria pulmonar y sus ramas. Defectos de llene centrales, que comprometen los segmentos distales de ambas arterias pulmonares con compromiso de todas las ramas lobares y segmentarias. Tronco de la arteria pulmonar de 32 mm de diámetro. Aumento de tamaño del ventrículo y la aurícula derecha, con relación VD/VI de 1.6. (VN menor de 1). Desviación del septo al lado izquierdo. Grandes vasos mediastínicos sin alteraciones. Árbol traqueo-bronquial principal permeable. Pulmones adecuadamente insuflados, sin imágenes de condensación ni nódulos. No se observan linfonodos mediastínicos aumentados de tamaño. Superficies pleurales y pericardio sin alteraciones. Esqueleto torácico sin lesiones traumáticas ni infiltrativas evidentes. Cambios degenerativos en la columna dorsal.
Impresión: Extenso tromboembolismo pulmonar bilateral agudo lobar y segmentario, con signos de sobrecarga ventricular derecha.